HALLAZGOS:
Tráquea y bronquios permeables, de calibre normal. Parénquima pulmonar de estructura conservada, sin focos de condensación ni nódulos sospechosos. No se observa derrame pleural. Grandes vasos de trayecto y calibre conservado. Vía venosa con extremo en vena cava superior. Corazón de tamaño normal. Pericardio sin alteraciones. Linfonodos periesofágicos discretamente aumentados de tamaño. Linfonodos hiliares normales. Hernias de Bochdalek bilateral con contenido adiposo.

IMPRESIÓN:
Linfonodos periesofágicos inferiores levemente aumentados de tamaño.